TOMOGRAFÍA COMPUTADA DE TÓRAX
DESCRIPCIÓN DE HALLAZGOS: Árbol tráqueo-bronquial principal derecho permeable. Neumonectomía izquierda. Espacio postneumonectomia ocupado prácticamente en su totalidad por liquido, con escaso gas en su porcion anterior, formando un nivel hidroaéreo, con algunas imagenes hiperdensas en los segmentos dependientes que pueden corresponder a coágulos. Aorta y vena cava de trayecto y calibre normal. Tronco de la arteria pulmonar y rama derecha sin alteraciones. Pulmon derecho bien insuflado, sin sombras de condensación ni nódulos. No se observa linfonodos mediastínicos aumentados de tamaño. Corazón de tamaño normal.